Tomografía computada de tórax
Hallazgos: Árbol traqueo-bronquial principal permeable. Atelectasias subsegmentarias en segmentos basales posteriores. No se identifican imágenes de condensación ni nódulos pulmonares mayores de 6 mm. Superficies pleurales y pericardio sin alteraciones. Corazón de tamaño normal. Grandes vasos mediastínicos de trayecto y calibre normales. No se observan linfonodos mediastínicos aumentados de tamaño. Esqueleto torácico sin lesiones traumáticas ni infiltrativas evidentes.
Impresión: Examen sin hallazgos patológicos.